Descripción de hallazgos:
Tráquea y bronquios principales permeables. No han aparecido nuevas lesiones nodulares. Los nódulos sólidos conocidos de 4 mm en segmento posterior del LSD (imagen 52), de 3 mm en segmento anterior del LSD (imagen 108), de 2 mm en segmento superior del LII (imagen 128), de 5 mm en el segmento basal medial del LID (imagen 216), de 5 mm en el segmento basal anteromedial del lóbulo inferior izquierdo (imagen 190) y de 5 en el segmento basal lateral del LII (imagen 222), no muestran cambios significativos de tamaño y morfología respecto a examen anterior. El nódulo sólido subpleural del segmento basal lateral del LID (imagen 240) mide en control actual 8 mm y ha disminuido levemente de tamaño (antes 10 mm). No se observa focos de condensación, derrame pleural ni neumotórax. Grandes vasos mediastínicos de calibre normal. Arteria subclavia derecha aberrante, con calcificaciones. Escasa calcificaciones parietales aórticas. No se observa linfonodos mediastínicos aumentados de tamaño. Corazón de tamaño normal. No se identifican lesiones óseas traumáticas ni destructivas evidentes. Reservorio de quimioterapia con extremo distal en vena cava superior.

Impresión:
Nódulos pulmonares sólidos estables. Nódulo pulmonar de aparición reciente, presenta leve disminución de tamaño. Ateromatosis aórtica.